Hallazgos: Árbol tráqueo-bronquial principal permeable. Bronquiectasias cilíndricas en el segmento medial del lóbulo medio, algunas con impactación mucosa. Pulmones bien insuflados, sin imágenes de condensación o nódulos sospechosos. No se observa derrame pleural. No se observa linfonodos mediastínicos aumentados de tamaño. Corazón de tamaño normal. Grandes vasos mediastínicos de trayecto y calibre normal. Nódulo del lóbulo tiroideo derecho de 14 mm.
Impresión diagnóstica: Bronquiectasias en el lóbulo medio. Nódulo tiroideo derecho.